Tomografía computada de tórax
Antecedentes clínicos de reemplazo valvular aórtico biológico antiguo. Valvula CE Perimount n23. Insuficiencia aórtica severa. Degeneración protésica. Observación leak paravalvular. Hallazgos. Reemplazo valvular aórtico protésico biológico perimount CE n 23, con signos tomográficos de degeneración estructural. Algunas calcificaciones en los senos de valsalva. No se observa restricción de movimiento de los velos valvulares en el presente examen. No hay evidencias de colecciones para valvulares ni trayectos que sugieran fugas perivalvulares. Los postes o pilares de la válvula protésica sobrepasan el límite del nacimiento de los ostium de las coronarias La distancia virtual valvular al ostium coronario izquierdo es de 7 mm y de 6 mm al ostium coronario derecho. La distancia desde el anillo valvular al ostium de la CD es de 12 mm y a derecha 11 mm. El seno coronario mide 34 x 34 x 32 mm. Aneurisma de aorta abdominal infrarrenal con diámetro máximo de 46 mm. Estenosis de la arteria ilíaca común izquierda con diámetro máximo de 5 mm. Medidas de la aorta: Aorta tubular ascendente con calcificación de grado 1, no elongada. Mide diámetros de 44 x 47 mm. Aorta ascendente distal con calcificaciones en paredes anterior, no elongada. Mide 33 x 37 mm. Arco aórtico con placa parcialmente calcificadas las paredes (calcificación grado 1) Mide 25 x 28 mm. Aorta torácica descendente proximal con elongación grado 2 y calcificaciones grado 1. Mide 26 x 34 mm. Placa ulcerada superior de 4 mm. Otras placas ulceradas de 3 mm en segmento 1/2. Aorta torácica descendente distal a nivel supradiafragmático mide 22 x 24 mm, con elongación grado 1 y calcificación grado 1. Placa ulcerada de 3 mm. Aorta abdominal suprarrenal con elongación grado 1, calcificación grado 1, que mide 24 x 25 mm. Aneurisma fusiforme de la aorta abdominal infrarrenal, con diámetros de 46 x 44 mm. Calcificación grado 2, elongación grado 1. Mide 8 cm en el eje cefalocaudal. Eje Ilio femoral: Arteria ilíaca común derecha con grado de calcificación 2, que mide 8 mm, grado elongación 3. Arteria ilíaca externa derecha de 6,7 x 7,4mm, grado calcificación 1, grado elongación 1. Arteria femoral común derecha con grado de calcificación 0, placa de ateroma hipodensas que determinan diámetro mínimo de 4,5 x 5,5mm, grado elongación 0. Ilíaca común izquierda de 5 mm, grado calcificación 2, grado elongación 1. Ilíaca externa izquierda, 6,8 x 7,1mm, grado calcificación 1, grado elongación 1 Arteria femoral común izquierda, con grado calcificación 1 y calcificaciones posteromedial. Mide 6,2 x 7,8 mm de diámetro, grado elongación 0. Ateromatosis parcialmente calcificado en tronco vasculares supraaórticos, con diámetros subclavio derecho de 4,6 mm e izquierdo de 4,5 nn. No se observan lesiones obstructivas. Signos de edema pulmonar, predominio en áreas dependientes. Corazón aumentado de tamaño. Moderada calcificación en arterias coronarias. Cerclajes esternales continuos. Cálculo 18 mm al interior de la vesícula biliar. Mioma calcificado uterino. El riñón izquierdo disminuido difusamente de tamaño, mide 8,6 cm de diámetro longitudinal. Estenosis mayor de 70% en el origen de la arteria renal izquierda. Múltiples fracturas flexo compresiva dorso lumbares. Anterolistesis degenerativa L4 sobre L5 y retrolistesis degenerativa L2-L3.
Impresión: Válvula protésica biológica aórtica, con signos tomográficos de degeneración estructural. No se observan trayectos paravalvulares. Estenosis de arteria ilíaca común izquierda. Ateromatosis aortocoronaria. Placas complejas en aorta torácica descendente. Aneurisma fusiforme de la aorta abdominal infrarrenal. Dilatación de aorta torácica ascendente. Signos de congestión pulmonar. Estenosis de arteria renal izquierda y atrofia renal.